Informe de TC de tórax

Hallazgos:
Examen técnicamente adecuado, con buena opacificación de la arteria pulmonar y sus ramas. Se identifica defectos de llene bilaterales del árbol bronquial, compatibles con trombos agudos. A derecha determina obstrucción parcial, se origina en la bifurcación de la arteria pulmonar extendiéndose hacia las arterias segmentarias del lóbulo inferior y hacia la porción proximal de la arteria del lóbulo superior. A izquierda, se origina en la bifurcación de la arteria pulmonar ocluyéndola completamente y extendiéndose a las arterias de los segmentos inferiores. Tronco de la arteria pulmonar de 25 mm de diámetro. Cámaras cardiacas de tamaño conservado, con relación VD/VI < 1. Restantes grandes vasos mediastínicos sin alteraciones. No se observan linfonodos mediastínicos aumentados de tamaño. Superficies pleurales y pericardio sin alteraciones. Árbol traqueo-bronquial principal permeable. Pulmones adecuadamente insuflados, sin imágenes de condensación ni nódulos. Esqueleto torácico sin lesiones.

Impresión diagnóstica:
Tromboembolismo pulmonar bilateral sin signos de sobrecarga derecha.